Tomografía computada de tórax

Hallazgos:
Adecuada opacificación de la arteria pulmonar y de sus ramas principales, no identificando defectos de llene en el árbol arterial pulmonar sugerentes de tromboembolismo pulmonar. Corazón de tamaño normal, con adecuada relación de las cámaras ventriculares (VD / VI menor de 1). Tronco de la arteria pulmonar de calibre normal. Aorta torácica permeable y de calibre normal en todos sus segmentos. Pericardio fino, sin derrame. Superficies pleurales sin alteraciones. Árbol traqueobronquial principal permeable, con algunas secreciones traqueales. No identifico focos de condensación ni nódulos mayores de 5 mm. Pulmones poco insuflados, con algunas opacidades periféricas y bandas en bases pulmonares de aspecto atelectásico. Linfonodos mediastínicos de tamaño normal. Esqueleto torácico sin lesiones infiltrativas evidentes. Secuelas de fractura en cuerpo del esternón y en múltiples arcos costales bilaterales. Calcificación gruesa en lóbulo tiroideo izquierdo.

Impresión:
Examen negativo para tromboembolismo pulmonar. Secuelas de fracturas costales bilaterales y del cuerpo del esternón.